TC de tórax

Hallazgos:
Se logra adecuado contraste a nivel de arteria pulmonar y ramas segmentarias. Se observa defecto de llene compatible con trombo en arteria para la língula y en relación al orgen de ramas basales izquierdas, especialmente a nivel de la rama para el segmento basal lateral. Arteria pulmonar a nivel de la bifurcación de calibre normal. Cámaras cardiacas de tamaño normal, sin desviación de septo y con relación VD/VI menor a 1. Árbol tráqueo-bronquial principal permeable. Grandes vasos mediastínicos de trayecto y calibre normal. Pulmones bien insuflados, sin imágenes de condensación, No se observa derrame pleural. Pequeña imagen nodular hipodensa en la periferia del lóbulo hepático derecho, podría corresponder a un quiste.

Impresión:
Tromboembolismo pulmonar segmentario izquierdo, sin signos de sobrecarga ventricular derecha.